INFORME DE TC DE TÓRAX
HALLAZGOS: Tráquea y bronquios principales permeables, de calibre y trayecto conservado. Grandes vasos mediastínicos de calibre y trayecto normales. La aorta ascendente mide 24 mm, la aorta descendente mide 21 mm. El tronco de la arteria pulmonar mide 24 mm. No se observan linfonodos aumentados de tamaño en el mediastino. Neumotórax derecho que ocupa aproximadamente el 35% del hemitórax. Pequeños quistes subpleurales menores de 5 mm en el segmento apical del lobulo superior derecho. No se observa áreas de condensación ni nódulos. No se observa derrame pleural. Corazón de tamaño normal. No se observa derrame pericárdico.
IMPRESIÓN: Neumotórax derecho